TC de tórax

Descripción de hallazgos:
Árbol traqueo-bronquial principal permeable. Pulmones adecuadamente insuflados, sin imágenes de condensación ni nódulos sospechosos. Mínimo enfisema paraseptal apical derecho. Superficies pleurales y pericardio sin alteraciones. Corazón de tamaño normal. Grandes vasos mediastínicos de trayecto y calibre normales. No se observan linfonodos mediastínicos aumentados de tamaño. Esqueleto torácico sin lesiones traumáticas ni sustitutivas. Aumento de tamaño tiroideo.

Impresión diagnóstica:
Mínimo enfisema pulmonar. Aumento de tamaño tiroideo.